Descripción de hallazgos:
Grandes vasos mediastínicos de trayecto y calibre normal. Persiste atelectásia completa del lóbulo medio, sin cambios significativos. Múltiples opacidades de patrón reticular, engrosamiento septal, bronquectasis por tracción bilaterales de predominio subpleural y basal, de mayor cuantía que en examen previo. No se observa derrame pleural. Adenopatías mediastínicas hiliares, subcarinales, paratraqueales, que han aumentado de tamaño con respecto a estudio previo, la mayor de 18mm. a nivel subcarinal. Corazón aumentado de tamaño.

Impresión:
Enfermedad pulmonar intersticial difusa con componente fibrótico, con mayor compromiso que en estudio previo. Aumento de tamaño de adenopatías hiliares y mediastínicas. Atelectasia del lóbulo medio, sin cambios.